TOMOGRAFÍA COMPUTADA DE TÓRAX

HALLAZGOS:
Examen técnicamente adecuado, con buena opacificación de la arteria pulmonar y sus ramas. No se observan defectos de llene en el árbol arterial pulmonar compatible con trombos. Tronco de la arteria pulmonar de 19 mm de diámetro. Cámaras cardiacas de tamaño conservado, con relación VD/VI < 1. Aorta de calibre normal, con placas de ateroma de aspecto mixto. No se observa derrame pelural ni neumotórax. Árbol traqueo-bronquial principal permeable. Pulmones con densidad reticular en segmentos basales posteriores, que puede estar en contexto de hipoinsuflación. Moderado enfisema centroacinar y paraseptal difuso, predominantemente en los lóbulos superiores. Pequeño foco de condensación en segmento basal posterior del lóbulo inferior izquierdo. Aeropatías hilares izquierdas de hasta 8 mm de diámetro mayor y de 9 mm a izquierda. Adenopatías mediastínicas, a nivel de la ventana aorto-pulmonar, paratraqueal izquierdas, subcarinal, de hasta 10 mm de diámetro menor. Estructura ósea sin lesiones traumáticas o destructivas. Nódulos suprarrenales bilaterales, de 28 mm a cada lado.

IMPRESIÓN DIAGNÓSTICA:
Examen sin evidencia de tromboembolismo pulmonar. Pequeño foco de condensación en el lóbulo inferior izquierdo. Moderado enfisema pulmonar. Adenopatías hiliares y mediastínicas. Ateromatosis de la aorta torácica. Nódulos suprarrenales de naturaleza indeterminada.